HALLAZGOS: Árbol traqueo-bronquial principal permeable. No se observan imágenes de condensación ni nódulos. Vidrio esmerilado difuso y de predominio en segmentos posteriores, asociado a engrosamiento septal bilateral y simétrico, compatible con edema. Derrame pleural bilateral, de mayor cuantía a derecha, con atelectasias pasivas de los segmento s posteriores de ambos lóbulos inferiores. Pericardio sin alteraciones. Corazón de tamaño normal. Grandes vasos mediastínicos de trayecto normales. Placas de ateroma aórticas y de troncos supraórticos. El tronco de la arteria pulmonar mide 33 mm, similar a estudio previo. No se observan linfonodos mediastínicos aumentados de tamaño. Esqueleto torácico sin lesiones traumáticas ni infiltrativas evidentes. Nódulos tiroideos hipodensas bilaterales.
IMPRESIÓN: Derrame pleural bilateral de mayor cuantía a derecha, con atelectasia pasiva de los segmento posteriores de ambos lóbulos inferiores y signos de congestión pulmonar. Dilatación del tronco de la arteria pulmonar. Ateromatosis aórtica y de troncos supraórticos.